Informe de TC de tórax

Hallazgos:
Árbol traqueo-bronquial principal permeable. Bronquiectasias cilíndricas basales bilaterales. Pulmones sin imágenes de condensación. Nódulo pulmonar de 4 mm en el segmento ápico-posterior de LSI (imagen 58). Leve enfisema centrolobulillar de predominio en ambas bases pulmonares. Bandas atelectásicas bibasales. Superficies pleurales y pericardio sin alteraciones. Corazón de tamaño normal. Grandes vasos mediastínicos de trayecto y calibre normales. Placas ateromatosas calcificadas aórticas, vasos supraaórticos y coronarios. No se observan linfonodos mediastínicos aumentados de tamaño. Esqueleto torácico sin lesiones traumáticas ni infiltrativas evidentes. Pequeña hernia diafragmática posteriores bilaterales.

Impresión:
Nódulo pulmonar izquierdo, inespecífico. Leve enfisema pulmonar. Bronquiectasias cilíndricas basales. Ateromatosis aórtica y coronaria.